Tomografía computada de tórax

Antecedente: Obs tromboembolismo pulmonar. Se cuenta con tomografía del 22 de julio para comparar. Elevado. En el territorio vascular pulmonar no se observan defectos de llene que sugieran tromboembolismo. El tronco de la arteria pulmonar es de calibre normal, mide 29 mm. Corazón de tamaño normal. Leve cantidad de líquido pericárdico. Aterosclerosis aórtica, de troncos supraaórticos y arterias coronarias. Estenosis moderada de la arteria subclavia izquierda. Linfonodos mediastínicos levemente aumentados de tamaño, sin cambios. Tráquea y bronquios permeables. Ha regresado el neumotórax presente en estudio anterior. Signos de hiperinsuflación pulmonar. Moderado a severo enfisema pulmonar de predominio centrolobulillar mayor en los lóbulos superiores. Cambios cicatriciales y nódulos pulmonares bilaterales benignos, sin cambios al comparar con estudio previo. No se observa derrame pleural. Leve enfisema subcutáneo izquierdo y mínimo a derecha. Estructura ósea ni cambios.

Impresión diagnóstica:
Examen sin hallazgos sugerentes de tromboembolismo pulmonar. Enfisema pulmonar. Cambios cicatriciales. Nódulos bilaterales residuales que pueden corresponder a broncoceles.